Hallazgos: Es posible evaluar hasta las ramas segmentarias. En estas condiciones no se observan defectos de llene que sugieran tromboembolismo. El tronco de la arteria pulmonar principal mide 26 mm. Corazón aumentado de tamaño a expensas principalmente de las cavidades izquierdas y la aurícula derecha. La relación ventrículo derecho - ventrículo izquierdo es menor de 1. Pericardio de grosor conservado. Aorta torácica de calibre normal. Linfonodos hiliares y mediastínicos sin alteraciones. Leve engrosamiento bronquial bilateral y de las cisuras que sugiere edema intersticial. Moderado derrame pleural bilateral mayor a derecha. Condensación y atelectasia en lóbulos inferiores asociado al derrame. Atenuación en vidrio esmerilado en las regiones dependientes de ambos pulmones. Nódulos pulmonares calcificados, el mayor de ellos ubicado a derecha de 17 mm. Leve enfisema pulmonar centrolobulillar.
Impresión: Examen negativo para tromboembolismo pulmonar hasta ramas segmentarias. Cardiomegalia dependiente principalmente de las cavidades izquierdas. Hallazgos compatibles con edema pulmonar. Moderado derrame pleural bilateral mayor a derecha. Enfisema pulmonar.